Informe de TC de tórax
Hallazgos: Árbol traqueo-bronquial principal permeable. Persisten los múltiples nódulos pulmonares en vidrio esmerilado, sin cambios en su morfología ni tamaño. No han aparecido otros nódulos. No se observan focos de condensación. No se observa derrame pleural ni pericárdico. No se observa adenopatías mediastínicas. Grandes vasos mediastínicos de trayecto y calibre normal. Tronco de arteria pulmonar de 24 mm. En el canal medular a nivel de T5, persiste de una lesión intrarraquídea densa, de aspecto no agresivo, sin cambios significativos. El resto de el esqueleto torácico sin cambios. Persiste lesión nodular exofítica con densidad partes blandas en el plano cutáneo de la pared torácica paraesternal izquierda inferior, sin cambios. Pequeños nódulos hipodensos tiroideos bilaterales. Hernia hiatal por deslizamiento.
Impresión: Pequeños nódulos tiroideos. Hernia hiatal. Resto sin cambios.